INFORME DE TC DE TÓRAX
ANTECEDENTES CLINICOS: Ca mama control. Se dispone de TC de 10/07/12 para comparar. HALLAGOS: Árbol traqueo bronquial principal permeable. No se observan las opacidades mal delimitadas peribronquiales y periféricas de segmentos apical y anterior de LSD, las cuales se han reemplazado por una banda fibrosa retractil, probablemente en contexto de una organización de neumonía actinica. Nódulos pulmonares observados en estudio previo permanecen sin cambios, si bien el de mayor tamaño ya no es visible, probablemente incluido en area retractil del LM. Tronco de arteria pulmonar mide 30 mm. Resto de los vasos mediastínicos de calibre normal. Corazón de tamaño normal. Pericardio sin alteraciones. No se observan Linfonodos mediastínicos mayores a 10 mm. Esqueleto torácico sin lesiones sospechosas, fracturas consolidadas a derecha.
IMPRESIÓN DIAGNÓSTICA: Nódulos pulmonares sin cambios con examen previo. Banda fibrosa, retráctil en campo derecho hacia anterior. Leve dilatación de tronco de arterial pulmonar.